Tomografía computada de tórax
Hallazgos: Traquea y bronquios permeables y de calibre normal. En el parénquima pulmonar no se observan focos de condensación ni nódulos.l No se observa derrame pleural. Grandes vasos de configuración y calibre conservado. Corazón de tamaño normal. No se observa linfonodos hiliares o mediastínicos aumentados de tamaño. Linfonodos cervicales inferiores y axilares normales.
Impresión: Examen sin hallazgos patológicos.